Descripción de hallazgos:
Tráquea y bronquios fuentes permeables. Grandes vasos mediastínicos de calibre y trayecto conservado. Pulmones bien insuflados. No se observan condensaciones. Se observa un quiste de aproximadamente 11 mm. en segmento superior del lóbulo inferior derecho de aspecto enfisematoso. No se observan linfonodos aumentados de tamaño. Corazón de tamaño conservado. Vía venosa subclavia izquierda con extremo distal en vena cava superior. En cortes abdominales altos destacan múltiples lesiones hipodensas sugerentes de implantes secundarios. No se observan lesiones óseas.

Impresión:
Examen sin evidencias de implantes secundarios a nivel pulmonar.